Informe de TC de tórax

Hallazgos:
Vía aérea principal permeable. No se observan imágenes de condensación. No se observa derrame pleural ni neumotórax. Grandes vasos mediastínicos de trayecto y calibre normales. Corazón de tamaño normal. Cuerpo extraño lineal ocupando el lumen del ventrículo derecho y aurícula derecha. No se observan linfonodos mediastínicos ni hiliares mayores de 10 mm. Menor tamaño del remanente tímico.

Impresión:
Examen sin cambios significativos.